Informe de TC de tórax

Hallazgos:
Árbol traqueo-bronquial principal permeable. No se observan focos de condensación. Nódulos subpleurales de hasta 5 mm con características de linfonodos intrapulmonares (imágenes 124, 132 y 259) sin variaciones desde 2018, benignos. No han aparecido nódulos sospechosos. Persisten las bandas atelectásicas de aspecto residual en ambos lóbulos inferiores, lóbulo medio y língula. Enfisema pulmonar centrolobulillar moderado con algunas bulas, estable. No se observa derrame pleural. Placa pleural calcificada de 7 mm costovertebral inferior derecha, sin cambios. Corazón de tamaño normal. Leve derrame pericárdico, de similar cuantía. Grandes vasos mediastínicos de trayecto y calibre normales. No se observa linfonodos mediastínicos aumentado de tamaño. Nódulo ovalado, hiperdenso de 4 mm mamario izquierdo. Quistes hepáticos sin variaciones. Divertículos de colon sin signos de complicación. Esqueleto torácico sin lesiones de aspecto agresivo.

Impresión diagnóstica:
Moderado enfisema pulmonar estable. Pequeño nódulo hiperdenso mamario izquierdo. Resto sin cambios significativos consignar.